TC de tórax

Hallazgos:
Vía aérea principal permeable. No se observa focos de condensación. Engrosamiento septal liso bilateral de predominio superior. Leve retículo subpleural aislado en los segmentos superiores de los lóbulos inferiores y escasas bronquiolectasias por tracción. Pequeños nódulos subsólidos centrolobulillares en el segmento basal anteromedial del lóbulo inferior izquierdo. No se observa nódulos sospechosos. Grandes vasos mediastínicos permeables y de calibre conservado. Placas de ateroma parcialmente calcificadas aórticas, algunas de superficie irregular en la aorta descendente. Corazón aumentado de tamaño por dilatación de la aurícula izquierda. Calcificaciones coronarias. No se observa derrame pericárdico. No se identifica adenopatías mediastínicas. Tiroides aumentada de tamaño, con nódulos bilaterales, los mayores a derecha. Secuelas de fracturas costales posteriores derechas. Acentuados cambios degenerativos vertebrales, con hipercifosis dorsal y acuñamientos vertebrales dorsales y lumbares multisegmentarios.

Impresión:
Pequeños nódulos subsólidos del lóbulo inferior izquierdo, de aspecto inflamatorio. Leve congestión pulmonar. Ateromatosis aortocoronaria. Dilatación aurícula izquierda. Aplastamientos vertebrales. Bocio nodular.